TC de tórax
Antecedentes: Cáncer de sigmoides, carcinomatosis. No se cuenta con examen previo.
Hallazgos: Vía aérea principal permeable. Ascenso del hemidiafragma derecho. No se observa focos de condensación. Atelectasias subsegmentarias bibasales y en el lóbulo medio. Numerosos nódulos pulmonares bilaterales sólidos de distribución aleatoria y de distintos tamaños, que varían entre 1 y 13 mm. Engrosamiento septal nodular perihiliar en lóbulos superiores, mayor a derecha. Derrame pleural laminar bilateral. Grandes vasos mediastínicos permeables. Extensas adenopatías cervicales inferiores izquierdas y mediastínicas prevasculares, paratraqueales superiores e inferiores bilaterales, subaórticas, subcarinales, paracardíacas derechas, retrocrurales derechas e hiliares bilaterales de hasta 22 mm Compromiso osteolítico del cuerpo vertebral T10, con disminución de altura de éste y leve componente de partes blandas asociado. Otras imágenes osteolíticas pequeñas difusas en el esqueleto axial.
Impresión: Nódulos pulmonares bilaterales, adenopatías cervicales inferiores, hiliares y mediastínicas y compromiso osteolítico vertebral compatibles con implantes secundarios. Signos de linfangitis carcinomatosa. Derrame pleural laminar bilateral.